Tomografía computada de tórax
Hallazgos: Examen técnicamente adecuado, con buena opacificación de la arteria pulmonar y sus ramas. Se observa múltiples defectos de llene centrales segmentarios bilaterales, en la arteria del lóbulo superior, medio e inferior derechos con distintos grados de compromiso subsegmentario. A izquierda, existen similares hallazgos en las arterias pulmonares subsegmentarias, principalmente para el lóbulo superior y en discreta menor medida para el lóbulo inferior. No se identifican focos de condensación ni nódulos sospechosos. Tronco de la arteria pulmonar levemente aumentado de calibre, mide 31 mm de diámetro. Cámaras cardiacas derechas aumentadas de tamaño, con desviación del septo interventricular a derecha y relación VD/VI > 1. Grandes vasos mediastínicos sin alteraciones. No se observan linfonodos mediastínicos aumentados de tamaño. Superficies pleurales y pericardio sin alteraciones. Árbol traqueo-bronquial principal permeable. Esqueleto torácico sin lesiones.
Impresión: Hallazgos compatibles con tromboembolismo pulmonar segmentario bilateral de aspecto reciente, asociado a signos de sobrecarga de las cavidad derechas.